Tomografía computada de tórax

Hallazgos:
Árbol traqueobronquial principal permeable, con algunas secreciones traqueales. Neumotórax bilateral, moderado a derecha y leve a izquierda, de menor cuantía que en el estudio previo. Tubos de drenaje pleural izquierdo y derecho sin cambios de posición. Disminución de densidad de las opacidades de esmerilado bilaterales. Persiste la dilatación bronquial del lóbulo inferiores. Aumento de tamaño de la bula apical derecha, la que mide 43 mm. Bula subpleural lateral derecha de similar tamaño. Similar leve derrame pleural derecho. Derrame pleural laminar izquierdo. Corazón de tamaño normal. No se observa derrame pericárdico. Ateromatosis cálcica de aorta y vasos coronarios. Catéter izquierdo con extremo distal en la vena cava superior. No se observan linfonodos mediastínicos ni hiliares aumentadas de tamaño. Se ha resuelto el enfisema las partes blandas torácicas izquierdas.

Impresión:
Neumotórax bilateral moderado derecha y leve izquierda, de menor cuantía. Leve derrame pleural bilateral, de reciente aparición a izquierda. Resto del examen sin cambios significativos.